TC DE TÓRAX
DESCRIPCIÓN DE HALLAZGOS: Árbol traqueo-bronquial principal permeable. Pulmones adecuadamente insuflados, sin imágenes de condensación ni nódulos sospechosos. Fino engrosamiento del intersticio periférico en el segmento lateral del lóbulo medio, inespecífico. Superficies pleurales y pericardio sin alteraciones. Corazón de tamaño normal. Calcificaciones en arterias coronarias. Grandes vasos mediastínicos de trayecto y calibre normales. Calcificaciones en el origen de la arteria subclavia izquierda y en aorta descendente. No se observa linfonodos mediastínicos aumentados de tamaño. Ganglios calcificados en la región subcarinal e hilio pulmonar izquierdo. Esqueleto torácico sin lesiones traumáticas ni infiltrativas evidentes. Espondilosis multisegmentaria. Pequeños nódulos tiroideos hipodensos bilaterales.
IMPRESIÓN: Sin evidencia de diseminación torácica. Ateromatosis aortocoronaria.